Hallazgos: Vía aérea principal permeable. No se identifican focos de condensación ni nódulos sospechosos. Fibrosis cortical en el vértice pulmonar izquierdo, probablemente secuela de neumonía actínica. Pequeño nódulo de 5 m en segmento basal posterior de morfología poligonal con aspecto de un linfonodo. Trazas de enfisema centroacinar. Tenue vidrio esmerilado en el segmento basal posterior derecho, posiblemente atelectasias por decúbito. No se identifica derrame pleural ni neumotórax. Corazón de tamaño normal. No se observa derrame pericárdico. Grandes vasos mediastínicos de trayecto y calibre normales. Calcificaciones parietales de la aorta y tronco arterial braquiocefálico izquierdo. No se observan linfonodos mediastínicas. No se identifica lesiones óseas traumáticas ni destructivas. Imagen densa mal delimitada en cuerpo vertebral de T11 lateralizada a izquierda, podría corresponder a un foco de enostosis.
Impresión diagnóstica: Trazas de enfisema centroacinar. Ateromatosis aórtica.